Tomografía computada de tórax

Hallazgos:
Árbol traqueo bronquial principal permeable. No se observan imágenes de condensación. Numerosos nódulos calcificados, el de mayor tamaño en el segmento apical del LSD mide 4 mm de aspecto benigno. No se observan nódulos de aspecto sospechoso. Corazón de tamaño normal. Grandes vasos mediastínicos de trayecto conservado. Leve dilatación del tronco de la arteria pulmonar, mide 32 mm. Placas ateromatosas de pared aórtica y vasos supraaórticos, algunas calcificadas. No se observan linfonodos mediastínicos aumentados de tamaño. Hemangioma en el cuerpo vertebral T10. Irregularidad y hundimiento de la cortical del 6to arco costal anterior derecho, inespecífico. Pequeña hernia hiatal.

Impresión diagnóstica:
No hay signos de diseminación del cáncer de próstata en el tórax. Leve dilatación del tronco de la arteria pulmonar